TC de tórax
Descripción de hallazgos: Examen técnicamente adecuado, con buena opacificación de la arteria pulmonar y sus ramas. En la arteria segmentaria para los segmentos basales del lóbulo inferior derecho, se identifican defectos de llene central en su lumen, compatibles con trombo Tronco de la arteria pulmonar de 28 mm de diámetro. Cámaras cardiacas de tamaño conservado, con relación VD/VI < 1. Grandes vasos mediastínicos y supra-aórticos de calibre conservado, con múltiples placas de ateroma mixtas. Calcificaciones en coronaria descendente anterior y circunfleja hacia la izquierda. Adenopatías paratraqueales inferiores derechas, han aumentado de tamaño, miden hasta 18mm y a izquierda miden14mm. Superficies pleurales y pericardio sin alteraciones. Árbol traqueo-bronquial principal permeable. Pulmones adecuadamente insuflados, con opacidad en vidrio esmerilado en el lóbulo superior derecho, mayor en el segmento anterior, donde se observan nódulos centrolobulillares algunos en árbol en brote, y otros con un halo en vidrio esmerilado, ausente en estudio previo. Los elementos descritos en estudio previo que sugieren fibrosis, caracterizados por bronquiectasias y bronquielectasias por tracción, mayor a derecha y bibasal, no presentan cambios. Marcapaso subcutáneo pectoral derecho con su extremo distal en ventrículo derecho. Esqueleto torácico sin lesiones traumáticas ni infiltrativas evidentes. En situación paraesofágica distal se identifica una colección de 25mm de diámetro con contenido hidroaéreo, observándose numerosas burbujas de gas subdiafragmático, asociado a pneumoperitoneo.
Impresión diagnóstica: Signos de tromboembolismo segmentario en rama de segmentos basales del lóbulo inferior derecho. Los hallazgos descritos en el lóbulo superior derecho, impresionan estar en contexto infeccioso. Pequeña colección hidroaérea paraesofágica derecha asociado a leve pneumoperitoneo.